TC de tórax

Hallazgos:
Árbol traqueo-bronquial principal permeable. Pulmones adecuadamente insuflados. Extensos focos de condensación, rodeados de opacidades en vidrio esmerilado con engrosamiento septal con patrón en empedrado, de distribución periférica y en menor medida peribroncovascular, de predominio hacia ambos bases. Superficies pleurales y pericardio sin alteraciones. Corazón de tamaño normal. Calcificación del plano valvular aórtico y de arterias coronarias. Grandes vasos mediastínicos de trayecto y calibre normales. Calcificación parietal aórtica y de vasos supraaórticos. No se observan linfonodos mediastínicos ni axilares aumentados de tamaño. Linfonodos subcarinales parcialmente calcificados. Esqueleto torácico sin lesiones infiltrativas ni traumáticas. Disminución difusa de la densidad hepática, compatible con esteatosis.

Impresión diagnóstica:
Hallazgos tomográficos altamente sugerentes de neumonía por COVID-19. Ateromatosis aortocoronaria y de vasos supraaórticos. Esteatosis hepática.